INFORME DE TC DE TÓRAX
HALLAZGOS: Arteria pulmonar adecuadamente contrastada, aumentada de calibre, mide hasta 32 mm. a nivel del tronco. No se observan defectos de llene sugerentes de tromboembolismo pulmonar. Aorta permeable de calibre normal. Corazón de tamaño normal, con relación VD / VI menor de 1 No se observan adenopatías mediastínicas o hiliares. Focos de condensación en ambas bases pulmonares, asociado a derrame laminar bilateral. Se observa leve engrosamiento septal, predominantemente hacia las bases pulmonares, compatible con cierto grado de edema.
IMPRESIÓN DIAGNÓSTICA: Examen negativo para tromboembolismo pulmonar. Condensaciones y derrame pleural laminar bibasal. Signos de hipertensión pulmonar